Tomografía computada de tórax

Descripción de hallazgos:
Árbol traqueobronquial principal permeable. Leve engrosamiento bronquial asociado a algunas secreciones en bronquios subsegmentarios y numerosas imágenes de impactación mucosa de la vía aérea distal, mayor hacia ambos lóbulos inferiores. No se observa focos de condensación. Bandas parenquimatosas basales izquierdas de aspecto atelectásico. Pequeños nódulos pulmonares bilaterales menores de 5 mm, con los de mayor tamaño en segmento superior del lóbulo inferior derecho (imagen 187) y en el segmento basal posterior del lóbulo inferior izquierdo (imagen 161). Superficies pleurales y pericardio sin alteraciones. Corazón de tamaño normal. Grandes vasos mediastínicos de calibre y trayecto conservado. Placas calcificadas parietales en cayado aórtico. No se observan adenopatías en el mediastino. Esqueleto torácico sin lesiones infiltrativas evidentes. Cambios degenerativos de columna dorsal. Pequeño cálculo de 2 mm en riñón izquierdo.

Impresión:
Cambios inflamatorios y numerosas imágenes de impactación mucosa de la vía aérea distal. Pequeños nódulos pulmonares bilaterales, inespecíficos. Ateromatosis aórtica. Nefrolitiasis izquierda.